INFORME DE TC DE TÓRAX
DESCRIPCIÓN DE HALLAZGOS: Examen técnicamente adecuado, con buena opacificación de la arteria pulmonar y sus ramas. No se observa defectos de llene en las ramas de la arteria pulmonar compatibles con trombos. Tronco de la arteria pulmonar de calibre normal, mide 27 mm de diámetro. Corazón de tamaño conservado, con relación VD/VI < 1. Calcificación de arterias coronarias y del anillo mitral. Restantes vasos mediastínicos de trayecto y calibre normal. Ateromatosis aórtica calcificada. No se observa linfonodos mediastínicos mayores de 10 mm. Tráquea y bronquios principales permeables, con algunas secreciones en el lumen de la tráquea. Impactaciones mucosas en la vía aérea distal, especialmente en el lóbulo superior derecho, lóbulo medio y língula. Pequeño foco de condensación periférico en el segmento lateral del lóbulo medio. Opacidades nodulares centrolobulillares en vidrio esmerilado bilaterales difusas, de predominio en lóbulo superior derecho, lóbulo medio y lóbulo inferior izquierdo. Nódulo calcificado de 3 mm (imagen 98) en segmento posterior del lóbulo superior derecho, benigno. No se observa lesiones óseas traumáticas ni destructivas. Aumento de tamaño nodular del lóbulo tiroideo izquierdo, con calcificaciones gruesas.
IMPRESIÓN: Examen sin evidencia de tromboembolismo pulmonar. Pequeño foco de condensación del lóbulo medio y signos de bronquiolitis infecciosa bilateral. Ateromatosis aórtica y coronaria. Bocio nodular.